INFORME DE TC DE TÓRAX
DESCRIPCIÓN DE HALLAZGOS: Árbol traqueo-bronquial principal permeable. Bronquiectasias arrosariadas en ápices de lóbulos superiores y bronquiectasias por tracción subpleurales con presencia de retículo subpleural de predominio en el tercio medio y focos de condensación parcheados periféricos que hacia superior, confluentes. No se observan nódulos sospechosos. Superficies pleurales y pericardio sin alteraciones. Corazón de tamaño normal. Leve ateromatosis calcificada coronaria. Aorta ascendente con aumento de su calibre, mide hasta 43 mm de diámetro, con calibre normal hacia distal. Calcificación y engrosamiento de válvula aortica. El tronco de la arteria pulmonar de calibre conservado mide hasta 29 mm. Los vasos supraaorticos elongados en sus trayectos y también presentan algunas placas calcificadas No se observan linfonodos mediastínicos aumentados de tamaño. Esqueleto torácico sin lesiones traumáticas ni infiltrativas evidentes. Cambios degenerativos de la 1ra articulación costoesternal, bilateral.
IMPRESIÓN: Examen sin hallazgos sugerentes de enfermedad pulmonar neoplásica en el tórax. Enfermedad pulmonar intersticial fibrosa de predominio en los lóbulos superiores que puede corresponder a una fibroelastosis pleuropulmonar. Una neumonía eosinofílica crónica o neumonia organizada parecen menos probables. Valvulopatía aórtica. Leve dilatación de aorta ascendente. Ateromatosis calcificada coronaria y aortica.